Tomografía computada de tórax
Descripción de hallazgos: Vía aérea principal permeable. No se observa condensaciones ni nódulos pulmonares mayores de 5 mm. Imágenes aisladas enfisema centrolobulillar. Grandes vasos del mediastino permeables y de calibre conservado. Corazón de tamaño normal. No se observa adenopatías mediastínicas o hiliares. Pequeña hernia hiatal con contenido adiposo. No se observa derrame pleural. Esqueleto torácico sin lesiones de tipo infiltrativo.
Impresión: Sin evidencias de diseminación secundaria. Hernia hiatal.